Tomografía computada de tórax

Hallazgos:
Vía aérea principal permeable. No se observan imágenes de condensación. Atelectasias subsegmentarias en lóbulo inferior derecho. Algunos nódulos pulmonares bilaterales menores de 4 mm, sin variaciones de tamaño respecto a examen previo. No se observa derrame pleural ni neumotórax. Aorta permeable y de calibre normal, con algunas placas de ateroma parietales aórticas y en troncos supraaórticos, los que se encuentran elongados. Aumento de calibre del tronco de la arteria pulmonar, mide 32 mm. Corazón de tamaño normal. Calcificaciones en arterias coronarias. Linfonodo hiliar izquierdo de 5 mm. Linfonodo prevascular derecho y linfonodos periesofágicos de hasta 8 mm. Glándula tiroides difusamente aumentada de tamaño, con múltiples imágenes nodulares hipodensas, algunas de ellas parcialmente calcificadas. Imágenes escleróticas en el aspecto anterior de los cuerpos vertebrales T7, T11 y L1, ya presentes en estudio de 2008.

Impresión:
Pequeños nódulos pulmonares bilaterales, de naturaleza indeterminada, estables en tamaño. Leve aumento de calibre del tronco de la arteria pulmonar. Ateromatosis cálcica aórtica, de tronco supraaórtico y arterias coronarias. Bocio multinodular. Imágenes escleróticas vertebrales, inespecíficas.